HALLAZGOS:
Vía aérea principal permeable. No se observa focos de condensación. Los nódulos pulmonares bilaterales descritos previamente no han variado de tamaño en forma significativa. No han aparecido nuevos nódulos. Corazón de tamaño normal. No se observa engrosamiento ni derrame pericárdico significativo. Grandes vasos mediastínicos permeables y de calibre conservado. No se observa engrosamiento ni derrame pleural. No se observa linfonodos mediastínicos ni hiliares aumentados de tamaño. El nódulo hipodenso tiroideo izquierdo no presenta cambios, mide 7 mm. Esqueleto torácico sin lesiones óseas traumáticas ni destructivas.

IMPRESIÓN:
Nódulos pulmonares bilaterales de naturaleza indeterminada, sin cambios. Nódulo tiroideo izquierdo sin variación de tamaño.